Tomografía computada de tórax

Hallazgos:
Examen técnicamente adecuado, con buena opacificación de la arteria pulmonar y sus ramas. No se observa defectos de llene en el árbol arterial pulmonar compatibles con trombos. Tronco de la arteria pulmonar de 27 mm de diámetro. Cámaras cardiacas de tamaño conservado, con relación VD/VI < 1. Grandes vasos mediastínicos sin alteraciones. No se observan linfonodos mediastínicos aumentados de tamaño. Superficies pleurales y pericardio sin alteraciones. Atelectasia del segmento medial del lóbulo medio. Árbol traqueo-bronquial principal permeable. Focos aislados de nodulos centrolobulillares y arbol en brote en los segmentos basales posteriores. No observo condensación ni nódulos. Esqueleto torácico sin lesiones.

Impresión:
Examen sin evidencias de tromboembolismo pulmonar. Atelectasia del segmento medial del lóbulo medio. Focos de árbol en brote y nódulos centrolobulillares en los segmentos basales posteriores, bilateral, que pueden estar en un contexto infeccioso.